Tomografía computada de tórax
Descripción de hallazgos: Cambios postquirúrgicos pulmonares bilaterales. Árbol traqueo bronquial principal permeable. No se observa imágenes de condensación ni neumotórax. Mínimo derrame pleural derecho, con colección hemática pleural posterior basal derecha de menor tamaño respecto a estudio previo. Leve derrame pleural izquierdo, con colección de densidad hemática en el aspecto basal posterior. Imagen masiforme de hasta 33 mm en división de bronquios segmentarios para el lóbulo inferior izquierdo, difícil de caracterizar en este estudio no contrastado y que podrían corresponder a un conglomerado de adenopatías hiliares. Resección de nódulos pulmonares izquierdos, persistiendo un nódulo sólido de mayor tamaño en el segmento basal posterior de 16 mm. También se observan otros nódulos de hasta 10 mm en língula y en lóbulo superior izquierdo. El pequeño nódulo pulmonar derecho de 5mm, no muestra cambios significativos. Engrosamiento pleural focal basal izquierdo, no presente en estudio previo. Pericardio sin alteraciones. Grandes vasos del mediastino de calibre conservado. Corazón de tamaño normal. No se observa linfonodos mediastínicos mayores de 10 mm. Fractura no desplazada del séptimo arco costal posterior derecho, sin cambios. Irregularidad e interrupción de la superficie cortical del aspecto posterior del manubrio esternal de naturaleza indeterminada, sin cambios significativos al comparar con estudios previos. Reservorio de quimioterapia en región pectoral derecha con extremo en aurícula derecha.
Impresión diagnóstica: Control de metastasectomía pulmonar, con persistencia de algunos nódulos pulmonares izquierdos compatibles con metástasis. Pequeño nódulo pulmonar derecho, estable. Han aparecido adenopatías hiliares izquierdas y engrosamiento focal pleural izquierdo. Leve derrame pleural izquierdo, con imagen sugerente de colección hemática. Persiste mínimo derrame pleural derecho, con colección hemática de menor tamaño.